Hallazgos:
Tráquea y bronquios principales permeables. Estructuras vasculares mediastínicas de trayecto y calibre normales. Escasas placas calcificadas en las paredes aórticas. No se observa linfonodos mediastínicos aumentados de tamaño. Corazón de tamaño normal. Pericardio fino. Extensas calcificaciones en arterias coronarias. En ambos pulmones se observa tenues áreas de atenuación en vidrio esmerilado con patrón en mosaico, con extensión cercana al 50% ( estimación visual). No se observa distorsión de la arquitectura pulmonar. En el lóbulo medio segmento lateral se observa discreta dilatación bronquia y en el segmento basal lateral del lóbulo inferior derecho una banda atelectásica periférica. No se observa derrame pleural. Colelitiasis. Nódulo suprarrenal derecho de 18 m diámetro con características de adenoma.

Impresión diagnóstica:
Control neumonia COVID19, con extenso compromiso pulmonar en vidrio esmerilado probablemente residual (no se cuenta con examenes previos para ver evolucion). Ateromatosis aortica y coronaria.